Informe de TC de tórax
Hallazgos: Vía aérea central permeable. Engrosamiento parietal bronquial difuso y bronquiectasias cilíndricas en ambos lóbulos inferiores. Pulmones poco insuflados. No se observan focos de condensación ni nódulos sospechosos. Focos parcheados de vidrio esmerilado de distribución peribroncovascular y predominio en lóbulos superiores. Tenue engrosamiento septal liso bilateral en segmentos basales. Atelectasias subsegmentarias y vidrio esmerilado bibasal de aspecto hipoventilatorio. Derrame pleural bilateral de leve cuantía a izquierda y laminar a derecha, sin signos de loculación. Corazón aumentado de tamaño expensa de cavidades izquierdas. No se aprecia derrame pericárdico significativo. Calcificaciones del plano valvular aórtico. Dilatación del tronco arteria pulmonar hasta 31 mm. Resto de los grandes vasos mediastínicos de trayecto y calibre normales. Ateromatosis aórtica y de arterias coronarias. Catéter central doble lumen pectoral izquierdo acodado a 35 mm de su ingreso al plano cutáneo, con extremo distal en aurícula derecha. No identifico adenopatías mediastínicas ni axilares. Esqueleto óseo torácico sin lesiones óseas de aspecto agresivo. Dilatación esofágica. Fracturas costales de aspecto antiguo del noveno y décimos arcos costales derechos, está última sin signos de consolidación. Ginecomastia bilateral.
Impresión: Signos de congestión pulmonar. Focos de vidrio esmerilado de distribución peribroncovascular, inespecíficos, podrían ser de origen inflamatorio infecciosoo estar en contexto de congestión. Derrame pleural bilateral de leve cuantía a izquierda y laminar a derecha. Cardiomegalia a expensas de cavidades izquierdas. Calcificaciones del plano valvular aórtico. Dilatación del tronco arteria pulmonar. Bronquiectasias cilíndricas bilaterales. Acodadura del catéter doble lumen pectoral izquierdo. Dilatación esofágica. Ateromatosis aortocoronaria.